TC de tórax

Hallazgos:
Aorta torácica y abdominal visible de calibre y trayecto conservados en todos sus segmentos, sin imágenes sugerentes de disección o aneurisma. Presenta mínimas placas hipodensas en el arco y segmento descendente torácico, sin signos de complicación. Tronco de la arteria pulmonar de 25 mm de diámetro. Corazón de tamaño normal. No se identifican linfonodos mediastínicos mayores 10 mm. Superficies pleurales y pericardio sin alteraciones. Árbol traqueo-bronquial principal permeable. Pulmones adecuadamente insuflados, sin imágenes de condensación ni nódulos mayores de 5 mm. Esqueleto torácico sin lesiones de aspecto agresivo. Se observa depresión de la cortical externa del arco anterolateral de la quinta costilla derecha. La porción visible del abdomen se identifica quiste renal simple izquierda de 14 mm. Osificaciones del ligamento interespinoso.

Impresión:
Depresión de la cortical externa del arco anterolateral de la quinta costilla derecha podría corresponder a pequeña fractura de contarse con antecedente traumático. Sin otros hallazgos significativos.